TC de tórax

Hallazgos:
Vía aérea principal permeable. No se observa imágenes de condensación. Algunos nodulos pulmonares bilaterales, la mayoría de ellos de densidad en vidrio esmerilado, que miden hasta 4 mm. Imágenes quísticas menores de 10 mm en lóbulo medio y lóbulos superiores. No se observa derrame pleural. Grandes vasos mediastínicos de calibre conservado, con algunas placas de ateroma parietales aórticas. Corazón de tamaño normal. Linfonodos hiliares bilaterales y retrocrurales de hasta 5 mm. Resesrvorio de quimioterapia en pared tóracica anterior izquierda con catéter con extremo en tronco venoso braquiocefálico izquierdo. Aumento de tamaño del lóbulo tiroideo derecho.

Impresión:
Nódulos pulmonares bilaterales, la mayoría en vidrio esmerilado, de naturaleza indeterminada. Ateromatosis cálcica aórtica. No se demostro adenopatias toracicas.